Descripción de hallazgos:
Tráquea y bronquios principales permeables. En el parénquima pulmonar no se observan nódulos, focos de condensación ni signos de enfermedad intersticial. Grandes vasos de configuración y calibre normal. Corazón de tamaño conservado. Timo de morfología y tamaño normal para la edad del paciente. No se observan linfonodos hiliares o mediastínicos aumentados de tamaño.

Impresión:
Examen sin hallazgos patológicos definidos.